TC de tórax

Descripción de hallazgos:
Árbol tráqueo-bronquial principal permeable. Grandes vasos mediastínicos de trayecto y calibre normal. Adenopatías paratraqueales derechas, paratraqueales izquierdas, subcarinales e hiliares a derecha de hasta 11mm de diámetro menor. En cortes abdominales también se observa adenopatía retroperitoneal de 12mm. Moderado enfisema paraseptal bilateral, mayor a derecha. Nódulo subpleurales de 4mm en el lóbulo medio. Condensación-atelectasia de los segmentos basales del lóbulo inferior derecho. Condensación del segmento medial del lóbulo medio. Moderado derrame pleural derecho. Corazón de tamaño normal.

Impresión:
Moderado enfisema bilateral, mayor a derecha. Moderado derrame pleural derecho. Condensación - atelectasia de los segmentos basales del lóbulo inferior derecho. Condensación del segmento medial del lóbulo medio. Nódulos subpleurales del lóbulo medio. Adenopatías mediastínicas y retroperitoneales.